Hallazgos: Tráquea y bronquios principales permeables y de calibre conservado. No se observan focos de condensación. Pequeño nódulo no mayor de 2 mm en el segmento anterior del lóbulo superior derecho. Superficies pleurales normales. Grandes vasos de configuración y calibre conservado. Ateromatosis aórtica de arterias coronarias. Corazón de tamaño normal. Cambios post quirúrgico por anastomosis de la región inferior del esófago. No se observan adenopatías hiliares o mediastínicas.
Impresión: Pequeño nódulo pulmonar derecho, más probablemente benigno. Ateromatosis aórtica y de arterias coronarias.